Tomografía computada de tórax

Descripción de hallazgos:
Árbol traqueo-bronquial principal permeable. Las extensas opacidades en vidrio esmerilado parcheadas bilaterales y periféricas se han hecho más condensantes y confluentes, presentan zonas de respeto lobulillar y mantienen distribución en lóbulos superiores, segmentos superiores de lóbulos inferiores, lóbulo medio y língula. No se identifican nódulos sospechosos. Ha aumentado el derrame pleural bilateral, actualmente de leve cuantía. Corazón de tamaño normal. Pericardio sin alteraciones. Grandes vasos mediastínicos de trayecto y calibre normales. Placas ateromatosas calcificadas aorticas. No se observan linfonodos mediastínicos aumentados de tamaño. Esqueleto torácico sin lesiones traumáticas ni destructivas. Catéter venoso subclavio derecho con extremo distal en tronco braquiocefálico. Nódulo tiroideo izquierdo de paredes calcificadas, mide 7 mm.

Impresión diagnóstica:
Evolución de los focos de vidrio esmerilado a condensación y con aspecto de una neumonía multifocal. Leve derrame pleural bilateral. Nódulo tiroideo izquierdo.